Tomografía computada de tórax

Descripción de hallazgos:
Árbol traqueo-bronquial principal permeable. Pulmones adecuadamente insuflados, con múltiples imágenes nodulares bilaterales sólidas y subsólidas de hasta 9mm, algunas de ellas formando imágenes de “árbol en brote”. Densidades parcialmente definidas en vidrio esmerilado de distribución bilateral, asociado a focos de condensación irregulares bilaterales. Múltiples bandas fibróticas asociadas a bronquiectasias por tracción, engrosamiento de las paredes bronquiales y lesiones cavitadas de hasta 55mm, algunas de ellas con contenido denso de morfología nodular. Corazón de tamaño normal. Grandes vasos mediastínicos de trayecto normal. Múltiples linfonodos mediastínicos e hiliares aumentados de tamaño, de hasta 13mm.

Impresión diagnóstica:
Los hallazgos descritos impresionan estar en contexto de compromiso inflamatorio-infeccioso secundario a infección por micobacterias.Se sugiere correlacionar con antecedentes clínicos.